Tomografía computada de tórax
Hallazgos: Adecuada opacificación de la arteria pulmonar y sus ramas principales, no identificando defectos de llene en el árbol arterial sugerentes de tromboembolismo pulmonar. Tronco de la arteria pulmonar de 28 mm, de calibre normal. Resto de grandes vasos mediastínicos de calibre normal. Corazón de tamaño normal, con adecuada relación de las cámaras ventriculares (VD / VI menor de 1). Se han agregado derrame pleural izquierdo leve y laminar a derecha. Aumento del líquido pericárdico, con leve derrame. Tráquea y bronquios principales permeables. Han aparecido extensas opacidades en vidrio esmerilado difuso bilateral de predominio central y que comprometen la totalidad de los lóbulos pulmonares siendo más evidente el compromiso de lóbulos superiores y lóbulo medio. Existen dos pequeños focos nodulares de condensación biapicales de hasta 14 mm. En lóbulos inferiores además se observa engrosamiento peribroncovascular y bandas parenquimatosas hacia las bases. Linfonodos mediastínicos de tamaño normal, sin cambios. Esqueleto torácico sin lesiones agresivas. Leve acuñamiento anterior del cuerpo vertebral T11, que no ha variado. Vía venosa central derecha con extremo distal en vena cava superior.
Impresión: Examen negativo para tromboembolismo pulmonar. Han aparecido extensas opacidades en vidrio esmerilado bilaterales y dos pequeños focos de condensación en ápices pulmonares de posible etiología infecciosa inflamatoria. Se ha agregado leve derrame pleural bilateral y pericárdico. Resto del estudio sin cambios.